Hallazgos:
Vía aérea principal permeable. No se identifican imágenes de condensación ni nódulos pulmonares mayores de 5 mm. Sin derrame pleural ni engrosamientos pleurales. Aorta torácica y arteria pulmonar de calibre conservado. Corazón de tamaño normal, sin derrame pericárdico. No se identifican adenopatías en el mediastino.

Impresión:
Examen sin hallazgos de significado patológico.